TC de tórax
Hallazgos: Árbol traqueo-bronquial principal permeable. Opacidades redondeadas en todos los lóbulos pulmonares, de distribución periférica y peribronquiovascular, que tienden a confluir hacia las bases. No se identifican nódulos sospechosos de malignidad. Superficies pleurales y pericardio sin alteraciones. Corazón de tamaño normal. Grandes vasos mediastínicos de calibre y trayecto conservado. No se identifican adenopatías mediastínicas. Esqueleto torácico sin lesiones traumáticas ni destructivas. De manera incidental se identifica disminución difusa de la atenuación del parénquima hepático.
Impresión: Hallazgos compatibles con neumonía COVID 19. Esteatosis hepática difusa.